Tomografía computada de tórax
Descripción de hallazgos: Bronquiectasias focales seculares del segmento anterior del LSD con imagen lineal adyacente de aspecto secuelar. No se aprecia condensación ni derrame pleural ni neumotórax. Nódulo de 5 mm en el segmento basal lateral del LID, calcificado (Imagen 190). No se evidencia otros nódulos. Superficies pleurales y pericardio sin alteraciones. Corazón de tamaño normal. Grandes vasos mediastínicos de trayecto y calibre normales. Ateromatosis cálcica de la aorta. No se observa linfonodos mediastínicos aumentados de tamaño. Cambios degenerativos de la columna vertebral sin lesiones óseas infiltrativas.
Impresión: Nódulo pulmonar derecho benigno, calcificado. Bronquiectasias apicales derechas de aspecto secuelar. Ateromatosis cálcica de la aorta.